Hallazgos:
Árbol traqueobronquial principal permeable. Parénquima pulmonar sin imágenes de condensación. Nódulo subsólido de 5 mm, en el segmento basal lateral del LID (Imagen 232). Nódulo sólido de 2 mm en el segmento superior del LII (Imagen 112). Nódulo pequeño calcificado en el segmento apicoposterior del LSI, de aspecto benigno (Imagen 80). Superficies pleurales y pericardio sin alteraciones. Corazón de tamaño normal. Grandes vasos mediastínicos de trayecto y calibre normales. Algunas placas calcificadas en aorta. No se observa linfonodos mediastínicos aumentados de tamaño. No se aprecia lesiones óseas traumáticas ni destructivas.

Impresión diagnóstica:
Nódulos inespecíficos pulmonares. Ateromatosis aortica.